TC de tórax

Hallazgos:
Prótesis en esófago torácico, con abundante contenido en su interior. En el aspecto anterior del tercio distal de la prótesis, se identifica una aparente defecto de la pared, con presencia de gas extraluminal. Se asocia a cambios inflamatorios periprotésicos difusos en el mediastino visceral. Inmediatamente caudal a la prótesis, se reconoce engrosamiento parietal concéntrico difuso e irregular del esófago y de la unión esófago-gástrica. Árbol traqueo-bronquial principal permeable. Múltiples nódulos sólidos pulmonares bilaterales de predominio biapical, de bordes espiculados, el mayor de ellos en el segmento apical del lóbulo superior derecho de 14 mm (imagen 42). Pequeño nódulos centrolobulillares, algunos con disposición "en árbol en brote" y otros nódulos sólidos con halo en vidrio esmerilado bilaterales, más confluentes y de mayor magnitud en ambos segmentos basales posteriores de los lóbulos inferiores. Engrosamiento septal liso difuso de predominio en el lóbulo inferior derecho. Superficies pleurales y pericardio sin alteraciones. Corazón de tamaño normal. Grandes vasos mediastínicos de trayecto y calibre normales. Ateromatosis calcificada en el arco aórtico. Reservorio de quimioterapia en región pectoral derecha, con Catéter venoso yugular derecho, con extremo distal en vena cava superior. Adenopatías hiliares y mediastínicas de hasta 18 mm en su eje menor. Esqueleto torácico sin lesiones traumáticas ni infiltrativas evidentes. En los segmentos abdominales visibles se reconoce múltiples lesiones focales hepáticas hipovasculares de hasta a 11 mm. Contenido hiperdenso vesícula sugerente de barro biliar. Quiste renal derecho de aspecto simple de 68 mm. Nódulo suprarrenal izquierdo de 25 mm.

Impresión diagnóstica:
Cambios inflamatorios y gas en el mediastino visceral, en relación a prótesis esofágica, que puede corresponder a mediastinitis. Engrosamiento parietal irregular del esófago torácico distal a la prótesis de aspecto neoplásico. Adenopatías hiliares y mediastínicas. Nódulos pulmonares sólidos de predominio en lóbulos superiores de aspecto secundario. Signos de bronquiolitis asociado a focos de condensación y áreas con atenuación en vidrio esmerilado parcheadas bilaterales de predominio bibasal, hallazgo que puede tener origen inflamatorio - Infeccioso. Se sugiere controlar. Engrosamiento septal basal derecho, que puede traducir linfangitis carcinomatosa. Lesiones focales hepáticas y nódulo suprarrenal izquierdo de aspecto secundario. Quiste renal derecho Bosniak I.